TC de tórax
Hallazgos: Examen técnicamente adecuado, se logra adecuada opacificación del tronco pulmonar, identificándose defectos de llene completo de ambas arterias pulmonares principales con extensión a sus respectivas ramas lobares. Dilatación de cámaras derechas, con inversión de la relación de tamaño normal VD/VI y desplazamiento del septo interventricular hacia el VI. Tronco de la arteria pulmonar de 27 mm de diámetro, con una relación tronco/aorta < 1. Aorta torácica de calibre normal. No se observan linfonodos mediastínicos aumentados de tamaño. Superficies pleurales y pericardio sin alteraciones. Árbol traqueo-bronquial principal permeable. Pulmones adecuadamente insuflados, sin imágenes de condensación ni nódulos sospechosos. Esqueleto torácico sin lesiones traumáticas ni destructivas evidentes.
Impresión: Tromboembolismo pulmonar agudo de ambas arterias pulmonares principales, con signos de sobrecarga de cámaras derechas.